Informe de TC de tórax

Hallazgos:
Numerosos nódulos pulmonares bilaterales de distintos tamaños de distribución al azahar. El mayor mide aproximadamente 1,8 cm. El árbol traqueobronquial principal se observa permeable. No se observan linfonodos mediastínicos aumentados de tamaño. Cámaras cardíacas de tamaño normal. Escasas placas calcificadas en las paredes aórticas. Tronco de la arteria pulmonar de calibre normal.

Impresión:
Nódulos pulmonares bilaterales compatibles con metástasis.